TC DE TÓRAX
DESCRIPCIÓN DE HALLAZGOS: Examen limitado por artefacto de movimiento. No se observan defectos de llene en el árbol arterial pulmonar compatibles con trombos. Tronco de la arteria pulmonar de 22 mm de diámetro. Cámaras cardiacas de tamaño conservado, con relación VD/VI < 1. Corazón de tamaño normal. No se observa derrame pericárdico. Calcificaciones en arterias coronarias. Grandes vasos mediastínicos de calibre normal. Linfonodos hiliares bilaterales y periesofáficos aumentados de tamaño, el mayor de ellos de hasta 15 mm, sin cambios. Tráquea y bronquios fuentes permeables, con algunas secreciones en el lumen. Se ha retirado el tubo endotraqueal. Secreciones en el bronquio lobar y segmentarios del lóbulo inferior izquierdo asociado a atelectasia completa y leve ascenso del hemidiafragma izquierdo ipsilateral, sin cambios. Han aparecido múltiples nódulos centrolobulillares e imágenes en “árbol en brote” en el lóbulo inferior derecho y lóbulo superior izquierdo. Moderado enfisema pulmonar paraseptal y centrolobulillar bilateral. Leve derrame pleural izquierdo. No se observa derrame a derecha. Glándula tiroides difusamente aumentada de tamaño, de estructura heterogénea. Sonda enteral con extremo infradiafragmático. Catéter venoso yugular izquierdo con extremo en tronco venoso braquiocefálico izquierdo.
IMPRESIÓN: Examen sin evidencias de tromboembolismo pulmonar. Los hallazgos descritos impresionan corresponder a una bronquiolitis infecciosa. Atelectasia completa del lóbulo inferior izquierdo con signos de obstrucción bronquial por secreciones, sin cambios. Resto del examen sin variaciones significativas.